TOMOGRAFÍA COMPUTADA DE TÓRAX
ANTECEDENTES CLÍNICOS: Cáncer de colon. Quimioterapia. Control.
HALLAZGOS: Árbol traqueo-bronquial principal permeable. No se observan imágenes de condensación. Nódulo pulmonar sólido de 3 mm en lóbulo superior derecho (imagen 92), sin cambios. Superficies pleurales y pericardio sin alteraciones. Corazón de tamaño normal. Aorta ascendente aumentada de calibre, mide 44 mm. Vena yugular interna izquierda colapsada kilo ocluida en su segmento proximal. Ateromatosis aortocoronaria y de vasos supraaórticos. Catéter con reservorio con extremo distal en vena cava superior. No se identifican linfonodos mediastínicos mayores de 10 mm. Esqueleto torácico sin lesiones traumáticas ni destructivas. Cambios degenerativos de columna dorsal.
IMPRESIÓN: Examen sin evidencias de diseminación torácica. Nódulo pulmonar en lóbulo superior derecho, sin cambios. Aorta ascendente aumentada de calibre. Ateromatosis aortocoronaria.